TC DE TÓRAX

HALLAZGOS:
Pulmones hipoinsuflados. No se observa signos de enfermedad intersticial. Estructuras vasculares mediastínicas sin alteraciones. No se observa linfonodos mediastínicos aumentados de tamaño. No se observa derrame pleural. Cámaras cardíacas de tamaño normal.